Hallazgos: Tráquea y bronquios principales permeables, de calibre y trayecto normales. Se observa algunas secreciones en el lumen traqueal. Persiste el engrosamiento de las paredes bronquiales en forma difusa, similar a lo observado en el examen previo disponible del 8 de septiembre de 2011. Atenuación en vidrio esmerilado, asociado a algunas condenaciones parchadas de distribución central, predominantemente en ambos lóbulos superiores y en segmento superior del lóbulo inferior izquierdo. Derrame pleural laminar bilateral. Enfisema paraseptal y centrolobulillar bilateral. No se observa neumotórax. Grandes vasos mediastínicos de calibre normal. La aorta ascendente mide 35 mm, la aorta descendente mide 27 mm. El tronco de la arteria pulmonar mide 30 mm. Corazón aumentado de tamaño. No se observa derrame pericárdico. Adenopatías paratraqueales inferiores izquierdas, la mayor de 12 mm de diámetro menor. En los segmentos visibles del abdomen se observa colelitiasis y unas pequeñas placas de ateroma calcificadas en aorta abdominal.
Impresión: Los hallazgos descritos en el parénquima pulmonar, impresionar estar en el contexto de cuadro de edema pulmonar y probable sobre infección agregada. Derrame pleural laminar bilateral. Enfisema pulmonar. Cardiomegalia. Colelitiasis. Ateromatosis cálcica de aorta abdominal.